ANTECEDENTES: Adenopatías en estudio. Tromboembolismo pulmonar. No se dispone de estudios previos para comparar.
HALLAZGOS: En el territorio vascular pulmonar no se observan defectos de llene que sugieran trombos. Tronco de la arteria pulmonar de calibre normal. Corazón normal, sin signos de sobrecarga derecha. Aorta ascendente con leve dilatación de la raíz, mide 41 mm. La aorta ascendente mide 34 mm y la descendente 25 mm. Linfonodos mediastínicos e hiliares de tamaño normal. Vía aérea permeable. No se observan focos de condensación o nódulos mayores 5 mm. Pequeña cicatriz parenquimatosa apical derecha. Banda atelectásica basal derecha. Estructura ósea sin lesiones. Pectus excavatum. Quiste renal izquierdo.
IMPRESIÓN DIAGNÓSTICA: Examen sin evidencia de tromboembolismo pulmonar. Leve dilatación de la raíz aórtica.